TC de tórax

Descripción de hallazgos:
Examen técnicamente adecuado, con buena opacificación de la arteria pulmonar y sus ramas. No se observan defectos de llene en el árbol arterial pulmonar compatibles con trombos. Tronco de la arteria pulmonar de 22 mm de diámetro. Cámaras cardiacas de tamaño conservado, con relación VD/VI < 1. Grandes vasos mediastínicos sin alteraciones. Ateromatosis aórtica. No se observan linfonodos mediastínicos aumentados de tamaño. Superficies pleurales y pericardio sin alteraciones. Árbol traqueo-bronquial principal permeable. Pulmones adecuadamente insuflados, sin imágenes de condensación ni nódulos. Atelectasias subsegmentarias bibasales mayores a derecha. Escaso enfisema centroacinar. Esqueleto torácico sin lesiones de aspecto agresivo. En las porciones visibles del abdomen se identifica hernia hiatal por deslizamiento y nefrolitiasis izquierda, de 3 mm, no obstructiva.

Impresión diagnóstica:
Examen sin evidencias de tromboembolismo pulmonar. Mínimo enfisema pulmonar. Ateromatosis aórtica. Hernia hiatal. Nefrolitiasis izquierda, no obstructiva.